TC de tórax

Descripción de hallazgos:
Tráquea y bronquios principales permeables, de calibre normal. Nódulo en vidrio esmerilado de 5 mm en segmento anterior del LSD. Otros dos nódulos subpleurales de 2 mm cada uno en este mismo lóbulo. Línea subpleural posterior en ambos lóbulos inferiores. No se observa derrame pleural. Grandes vasos de trayecto normal. La aorta ascendente mide 34 mm y la descendente 28 mm. El tronco de la arteria pulmonar mide 24 mm. Algunas calcificaciones parietales de la aorta y tronco braquiocefalico. Corazón de tamaño normal. No se observan linfonodos aumentados de tamaño.

Impresión:
Nódulos pulmonares del LSD, uno de ellos subsólido, se sugiere control en 6 meses.